Informe de TC de tórax

Hallazgos:
Examen técnicamente adecuado, con buena opacificación de la arteria pulmonar y sus ramas. No se observan defectos de lleno en árbol arterial pulmonar sugerente de trombos. Cambios postquirúrgicos de revascularización miocárdica. Cardiomegalia global de predominio ventricular izquierdo, con relación VD/VI < 1. Restantes cámaras cardíacas de tamaño normal. No se observa derrame pericárdico. Tronco de la arteria pulmonar de calibre normal, mide 26 mm. Grandes vasos mediastínicos sin alteraciones. Pequeñas adenopatías hiliares hasta 7 mm, inespecíficas. No se observan adenopatías mediastínicas. Hernia hiatal con ascenso de unión gastroesofágica, fondo y parte del cuerpo gástrico al tórax, sin signos de complicación. Leve derrame pleural bilateral, asociado a bandas atelectásicas bibasales. Árbol traqueo-bronquial principal permeable. No se observan focos de condensación ni nódulos pulmonares sospechosos. Nódulo calcificado de 4,5 mm en el segmento anteromedial del lóbulo inferior izquierda (imagen 221), benigno y sin cambios. Marcapasos en el espesor del tejido celular subcutáneo de la región pectoral izquierda con electrodos continuos con extremo distal en aurícula y ventrículo derechos. Sutura metálica esternal distal discontinua.

Impresión:
Examen negativo para tromboembolismo pulmonar. Cardiomegalia global, de predominio ventricular izquierdo. Leve derrame pleural bilateral. Hernia hiatal no complicada.